Informe de TC de tórax
Descripción de hallazgos: Árbol tráqueo-bronquial principal permeable. Grandes vasos mediastínicos de trayecto y calibre normal. Ateromatosis aórtica y arterias coronarias. Pulmones bien insuflados. Persiste condensación y áreas de vidrio esmerilado del los segmentos basales del lóbulo inferior izquierdo, sin cambios con respecto al estudio previo. Pequeños nódulos pulmonares sin variaciones Derrame pleural izquierdo leve, sin cambios. No se observa neumotórax. Adenopatías mediastínicas sin variaciones. Corazón de tamaño normal.
Impresión: Condensación basal izquierda sin variaciones significativas con respecto a estudio previo Derrame pleural izquierdo leve. Nódulos pulmonares sin variaciones Ateromatosis cálcica aórtica